Tomografía computada de tórax

Hallazgos:
Árbol traqueo-bronquial principal permeable. Foco en vidrio esmerilado en segmento anterior de lóbulo superior derecho, no visible en estudio previo. Persiste nódulo subsólido de 3,5 mm en el lóbulo medio (imagen 175). Existen atelectasias subsegmentarias en lóbulo medio y língula y atelectasia parcial de los lóbulos inferiores. Moderado derrame pleural bilateral, de mayor cuantía que en estudio previo. Severo derrame pericárdico, sin cambios respecto a estudio previo. Corazón de tamaño aumentado, a expensas de aurícula y ventrículo derechos. Calcificación de arterias coronarias. Dilatación de la aorta ascendente de hasta 43 mm. Ateromatosis cálcica de la raíz, arco aórtico y aorta descendente. Dilatación severa del tronco de arteria pulmonar. Persiste defecto de llene segmentario de la rama de arteria pulmonar para el lóbulo inferior izquierdo. No se observa ganglios mediastínicos aumentados de tamaño. Esqueleto torácico sin lesiones traumáticas ni destructivas.

Impresión:
Foco en vidrio esmerilado en el lóbulo superior derecho nuevo, que puede ser de origen inflamatorio-infeccioso. Severo derrame pericárdico. Cardiomegalia, dilatación de cavidades derechas y signos de hipertensión pulmonar.. Moderado derrame pleural bilateral, de mayor cuantía que en estudio previo. Dilatación de la aorta ascendente. Nódulo subsólido derecho de naturaleza indeterminada. Ateromatosis cálcica aorto-coronaria.